Informe de TC de tórax

Hallazgos:
Examen técnicamente adecuado, con buena opacificación de la arteria pulmonar y sus ramas. No se observan defectos de llene en el árbol arterial pulmonar compatibles con trombos. Tronco de la arteria pulmonar de 29 mm de diámetro. Cámaras cardiacas de tamaño conservado, con relación VD/VI < 1. Grandes vasos mediastínicos sin alteraciones. Placas de ateroma parcialmente calcificados del arco aórtico, la aorta descendente, arterias coronarias y vasos supraaórticos. Linfonodos supraaórtico izquierdo y paratraqueal inferior izquierdos calcificados, de hasta 7 mm. Superficies pleurales y pericardio sin alteraciones. Árbol traqueo-bronquial principal permeable. Leve enfisema centro lobulillar de predominio los lóbulos superiores. No se observa imágenes de condensación ni nódulos mayores de 6 mm. Banda atelectásica lingular izquierda. Tenues opacidades en vidrio esmerilado asociado a retículo subpleural y basales y en el aspecto más posterior de ambos lóbulos superiores. No se observan panalización. Pequeña imagen de aspecto quística basal posterior izquierda. Esqueleto torácico sin lesiones destructivas. Espondilosis dorsal.

Impresión diagnóstica:
Examen sin evidencias de tromboembolismo pulmonar. Ateromatosis aortocoronaria y de vasos supraaórticos. Leve enfisema centrolobulillar.